TC de tórax
Hallazgos: Control, tabaquismo crónico. Hallazgos. Vía aérea principal permeable. No se observa focos de condensación ni nódulos de carácter sospechoso. Escaso vidrio esmerilado periférico con leve respeto subpleural lóbulos inferiores, de predominio a derecha, derecho, sin bronquiolectasias por tracción ni panal. Algunas densidades en vidrio esmerilado centrolobulillares en el segmento basal anteromedial del lóbulo inferior izquierdo. Trazas de enfisema centroacinar. No se observa derrame pleural. Grandes vasos mediastínicos de calibre normal. Calcificaciones parietales aórticas y el origen de los troncos supraaórticos. Corazón de tamaño normal. Extensas calcificaciones en arterias coronarias. No se observa derrame pericárdico. Pequeña hernia hiatal por deslizamiento. No se observan linfonodos mediastínicos mayores de 10 mm. Sin lesiones óseas de carácter agresivo. Cambios degenerativos en columna vertebral, con leve disminución de altura anterior de cuerpos vertebrales dorsales medios. Disminución difusa de la densidad hepática.
Impresión diagnóstica: Vidrio esmerilado periférico en lóbulos inferiores, sugerente de enfermedad pulmonar intersticial. Signos de bronquiolitis en el lóbulo inferior izquierdo. Ateromatosis aortocoronaria. Hernia hiatal. Esteatosis hepática difusa.